Hallazgos: Reemplazo protésico de aorta ascendente. La colección líquida peri aórtica ha disminuido discretamente de tamaño. Ha desaparecido el derrame pericárdico. La esternotomía se observa dehiscente, con pérdida de definición y reabsorción de los bordes óseos. Aumento de densidad de las partes blandas adyacentes, particularmente en relación al extremo distal del esternón (pre y retroesternal) La aorta descendente muestra un flap de disección que se extiende hasta la aorta abdominal, con importante reducción de amplitud del lumen verdadero. Los grandes vasos supraaórticos se observan permeables. La arteria mesentérica superior y tronco celiaco nacen del lumen falso. Bandas atelectasicas en ambos lóbulos inferiores. Tráquea y bronquios principales permeables.
Impresión: Disección aórtica tipo A operada. Signos sugerentes de osteomielitis en relación a esternotomía.